Informe de TC de tórax

Hallazgos:
Vía aérea principal permeable. No se identifican imágenes de condensación ni nódulos sospechosos. No se reconoce derrame pleural. Grandes vasos mediastínicos de calibre y trayecto conservados. Ateromatosis calcificada en región sinusal aórtica, arco aórtico y vasos supraaórticos. Corazón de tamaño normal. Ateromatosis calcificada de vasos coronarios. No se identifica derrame pericárdico. Linfonodos hiliares y mediastínicos de mayor tamaño que lo habitual, aunque menores de 10 mm en el eje menor. Esófago normal. Esqueleto sin lesiones infiltrativas.

Impresión:
Linfonodos hiliares y mediastínicos levemente aumentados de tamaño. Ateromatosis calcificada aórtica y de vasos coronarios.